Hallazgos:
Árbol traqueo-bronquial principal permeable. Pulmones sin imágenes de condensación. Opacidad nodular en vidrio esmerilado de 8 mm en el segmento apical del lóbulo superior derecho (imagen 62). Persisten varios nódulos sólidos de hasta 5 mm bilaterales de distribución aleatoria, que no han variado en forma significativa y no han aparecido nuevos nódulos. Superficies pleurales y pericardio sin alteraciones. Corazón de tamaño normal. Grandes vasos mediastínicos de calibre normal. No se observan linfonodos mediastínicos mayores de 10 mm. Esqueleto torácico sin lesiones traumáticas ni infiltrativas.

Impresión:
Nódulos pulmonares bilaterales, sin cambios con respecto a examen previo.